TC de tórax

Descripción de hallazgos:
Examen técnicamente adecuado, con buena opacificación de la arteria pulmonar y sus ramas. No se observan defectos de llene en el árbol arterial pulmonar compatibles con trombos. Tronco de la arteria pulmonar de 29 mm de diámetro. Cámaras cardiacas de tamaño conservado, con relación VD/VI < 1. No se observa derrame pericárdico. Grandes vasos mediastínicos de trayecto y calibre normales. Adenopatías subaórtica, paratraqueal inferior derecha, subcarinal e hiliares de hasta 11 mm. No se observa derrame pleural. Árbol traqueo-bronquial principal permeable. Pulmones adecuadamente insuflados. Extensos focos parcheados de opacidades en vidrio esmerilado, algunos condensantes, de distribución periférica y centrolobulillar, de predominio en lóbulos inferiores. Esqueleto torácico sin lesiones traumáticas ni infiltrativas evidentes.

Impresión diagnóstica:
Examen sin evidencias de tromboembolismo pulmonar. Hallazgos altamente sugerentes de neumonía por COVID-19, correlacionar con antecedentes y clínica. Adenopatías mediastínicas e hiliares.